TC DE TÓRAX
HALLAZGOS: Ascenso diafragmático derecho. Árbol traqueo-bronquial principal permeable. Bronquiectasia aislada en el segmento apical del lóbulo superior derecho. No se observa foco de condensación ni nódulos sospechosos. Persisten las atelectasias de los segmentos basales de lóbulo inferior derecho y del segmento basal posterior izquierdo, sin cambios significativos. Se han agregado bandas atelectásicas del segmento lateral del lóbulo medio. Disminución del derrame pleural derecho, de leve cuantía. Mínimo derrame pleural izquierdo. Corazón de tamaño normal. Calcificaciones coronarias. Grandes vasos mediastínicos de trayecto y calibre conservados. Mínimas placas de ateroma calcificadas en el arco aórtico. Persiste la imagen lineal excéntrica hipodensa en la vena yugular interna derecha, sugerente de trombo. Similar tamaño del linfonodos en cadena mamaria interna derecha de 5 mm, sin cambios. No ha aparecido adenopatías mediastínicas. Catéter venoso central derecho con extremo distal en vena cava superior. Se ha retirado la sonda enteral. Resto del estudio sin cambios.
IMPRESIÓN: Disminución del derrame pleural derecho, actualmente leve. Derrame pleural laminar izquierdo.. Atelectasias bibasales, sin variación significativa. Resto del estudio sin nuevos hallazgos.